Informe de TC de tórax
Hallazgos: Contraste adecuado de la arteria pulmonar y sus ramas, no se identifica defectos de llenado que sugieran trombos en este control. Tronco de la arteria pulmonar de calibre normal, mide 26 mm. Aorta permeable de calibre normal, con algunas calcificaciones parietales. Dilatación del VD. No se observa derrame pericárdico. No ha aparecido derrame pleural ni neumotórax. Algunos linfonodos mediastínicos menores de 10 mm. Vía aérea principal permeable. Leve dilatación bronquial cilíndrica bilateral difusa. Leve disminución de tamaño de los focos de condensación y vidrio esmerilado bilaterales; persisten condensaciones periféricas en los lóbulos superiores y regiones medias, mientras que en las bases Se observa vidrio esmerilado difuso. Ascenso diafragmático derecho. Sin lesiones óseas de carácter agresivo.
Impresión: Sin evidencia de tromboembolismo pulmonar. Leve disminución del compromiso pulmonar bilateral, aún persisten algunos signos de organización. Dilatación ventricular derecha. Ateromatosis aórtica.